Informe de TC de tórax
Descripción de hallazgos: Tráquea y bronquios permeables, de calibre normal. Leve enfisema pulmonar en los lóbulos superiores. Nódulo de 5 mm en el segmento anterior del lóbulo superior derecho y nódulo de 3 mm en el lóbulo medio. No se observan focos de condensación. Superficies pleurales normales. Grandes vasos de trayecto y calibre. Placas de ateromas calcificadas en la pared aórticas y en arterias coronarias. Corazón de tamaño normal. Pericardio sin alteraciones. Linfonodos mediastínicos e hiliares levemente aumentados de tamaño. Enfermedad degenerativa de columna dorsal. No se observan signos de lesiones óseas destructivas.
Impresión: Enfisema pulmonar. Pequeños nódulos derechos de naturaleza indeterminada. Arteriosclerosis aórtica y coronaria. Linfonodos mediastínicos e hiliares levemente aumentados de tamaño.